TOMOGRAFÍA COMPUTADA DE TÓRAX

DESCRIPCIÓN DE HALLAZGOS:
Árbol traqueo-bronquial principal permeable. Múltiples opacidades nodulares centrolobulillares, algunos de ellos con patrón de "árbol en brote", ubicados predominantemente en el lóbulo medio y en el segmento basal lateral y basal posterior, estos último más confluentes. Algunos nódulos sólidos de hasta 6 mm, a modo de ejemplo en el segmento apical de lóbulo superior derecho (Imagen 65) y otro periférico en el segmento lingular (Imagen 182). Superficies pleurales y pericardio sin alteraciones. Algunas imágenes quísticas aéreas agrupadas en el segmento basal medial del lóbulo inferior derecho. Grandes vasos mediastínicos de calibre y trayecto conservados. Corazón de tamaño normal. No se observan adenopatías mediastínicas. Linfonodo retrocrural derecho de 7mm, inespecífico. Esqueleto sin lesiones traumáticas. Pequeña imagen ovalada de bordes escleróticos bien definidos en el arco costal anterior de la cuarta costilla derecha, de aspecto no agresivo.

IMPRESIÓN:
Signos de bronquiolitis infecciosa de predominio en los lóbulos medio e inferior derecho. Nódulos sólidos bilaterales, posiblemente de origen inflamatorio - Infeccioso. Quistes pulmonares agrupados en lóbulo inferior derecho.